TC de tórax
Hallazgos: Tráquea y bronquios principales permeables, abundante contenido mucoso ocupando los bronquios segmentarios del lóbulo inferior derecho y parcialmente el bronquio lobar ipsilateral. Respecto de exámenes previos persiste un nódulo subsólido con broncograma aéreo en el segmento superior del lóbulo superior derecho, que en el presente control mide 10 mm (imagen 115). Tenues áreas de aumento de la densidad del parénquima en vidrio esmerilado de predominio basal. Tronco de la arteria pulmonar aumentado de calibre hasta 34 mm. Linfonodos mediastínicos prevascular, paratraqueales inferiores y subcarinales. Los cortes del abdomen superior muestran pequeños cálculos vesiculares. Leve dilatación de la aorta ascendente hasta 4 cm.
Impresión diagnóstica: Signos de hipertensión pulmonar. Compromiso de la vía aérea de predominio en el lóbulo inferior derecho, con abundante impactación mucosa a nivel segmentario. Nódulo de aspecto sospechoso en el lóbulo superior derecho, con escasa variación de tamaño desde año 2011, plantea una lesión neoplásica de bajo grado, versus hiperplasia adenomatosa atípica. Leve dilatación de la aorta ascendente.